TC de tórax
Hallazgos: Examen técnicamente adecuado, con buena opacificación de la arteria pulmonar y sus ramas. No se observan defectos de llene en el árbol arterial pulmonar compatibles con trombos. Tronco de la arteria pulmonar de 24 mm de diámetro. Cámaras cardiacas de tamaño conservado, con relación VD/VI < 1. No se observa derrame pericárdico. Calcificaciones coronarias y de planos valvulares. Grandes vasos mediastínicos sin alteraciones. Ateromatosis parcialmente calcificada aórtica y de vasos supraaórticos. No se observan linfonodos mediastínicos aumentados de tamaño. No se observa derrame pleural. Árbol traqueo-bronquial principal permeable. Engrosamiento de las paredes bronquiales, con algunas bronquiectasias cilíndricas en la língula asociado a áreas de impactación mucosa. Numerosos nódulos centrolobulillares y con morfología en "árbol en brote" en ambos campos pulmonares, principalmente en el lóbulo superior derecho, asociados a pequeños focos de relleno alveolar, áreas de vidrio esmerilado y pequeñas condensaciones segmentarias en el en el lóbulo superior derecho y la língula. Esqueleto óseo sin evidencias de lesiones óseas traumáticas ni infiltrativas.
Impresión: Examen sin evidencia de tromboembolismo pulmonar. Pequeños focos de condensación y signos de bronquiolitis infecciosa bilateral, considerar dentro de las etiologías micobacterias. Ateromatosis aórtica, coronaria y de vasos supraaórticos.